Informe de TC de tórax
Hallazgos: Tráquea y bronquios principales permeables. Pequeña impactación mucosa en la porción distal de la tráquea. No se observa focos de condensación pulmonar. Estabilidad en el tamaño de los nódulos sólidos pulmonares en el segmento anterior del LSI (Imagen 113), en el segmento basal posterior del LII (imagen 188) y en el segmento basal lateral del LID (Imagen 229). No han aparecido nuevos nódulos. Superficie pleural y pericárdica sin alteraciones relevantes. No han aparecido linfonodos mediastínicos ni hiliares mayores de 10 mm. No se identifica lesiones óseas de aspecto infiltrativo. Reservorio de quimioterapia proyectado en región pectoral con extremo distal de catéter en vena cava superior. Presencia de tejido tímico en el mediastino anterior, posiblemente por hiperplasia.
Impresión diagnóstica: Pequeños nódulos pulmonares bilaterales de aspecto indeterminado, sin cambios significativos.